TOMOGRAFÍA COMPUTADA DE TÓRAX

HALLAZGOS:
Árbol traqueo-bronquial principal permeable. Incontables nódulos pulmonares de diferentes tamaños, los cuales presentan una distribución al azar, compatibles con implantes secundarios, ya conocidos. Algunos de estos nódulos presentan base pleural. Escaso enfisema paraseptal apical bilateral, con presencia de algunas bulas a este nivel, la mayor de 20 mm en segmento anterior del lóbulo superior derecho. Focos de condensación bibasales, que dada la presencia de leve derrame pleural bilateral con atenuación de líquido, pueden tener un componente atelectásico pasivo. Pericardio sin alteraciones. Corazón de tamaño normal. Grandes vasos mediastínicos de trayecto y calibre normales. Múltiples adenopatías mediastínicas, las de mayor tamaño de ubicación para traqueal baja derecha y subcarinal de hasta 30 y 34 mm respectivamente. Adenopatias axilares bilaterales, mayores a izquierda, algunas con centro hipodenso. Lesiones líticas de aspecto agresivo en cuerpos vertebrales de T1, T2, T3 y T4. Destaca también aplastamiento del cuerpo vertebral de C7 en disposición de “vertebra plana”, de parcial caracterización en este estudio no dirigido. A nivel abdominal se observan múltiples lesiones focales hepáticas, que impresionan en similar contexto a las ya descritas en el parénquima pulmonar, algunas de ellas con áreas de menor densidad en su centro, lo que pudiese reflejar necrosis. Nódulo suprarrenal izquierdo, de 10 mm, con atenuación de 39 UH, de naturaleza indeterminada.

IMPRESIÓN:
Antecedente de melanoma metastasico, con compromiso extenso compromiso secundario pulmonar, mediastinico, pleural, hepatico y óseo segun lo descrito. Derrame pleural bilateral. Escaso enfisema paraseptal apical bilateral Focos de condensación-atelectasia en ambos lóbulos inferiores. Nódulo suprarrenal izquierdo, de naturaleza indeterminada.